Hallazgos: Cánula de traqueostomía bien posicionada. Tráquea y grandes bronquios permeables, de calibre normal. Parénquima pulmonar regularmente insuflado, presentando tenues opacidades lineales periféricas, sin panal. Nódulo de 2 mm en el lóbulo superior izquierdo (imagen 70), sin cambios. No se demostró adenopatías hiliares ni mediastínicas. Ateromatosis aórtica y leve ectasia de aorta ascendente sin cambios. Caja de marcapasos en pared torácica superior izquierda con electrodos en la aurícula y región apical del VD. No se demostró lesión esquelética destructiva.
Impresión: Pequeño nódulo pulmonar, estable. Escasas opacidades intersticiales en parénquima pulmonar, sin caracteres de especificidad y sin cambios. Ateromatosis aórtica.